Informe de TC de tórax

Hallazgos:
Árbol tráqueo-bronquial principal permeable. En el parénquima pulmonar se visualiza algunos nódulos de pequeño tamaño no calcificados, un nódulo de 2 mm en la región central del lóbulo superior derecho, dos nódulos de 3 mm subpleurales en el segmento lingular superior. No observo masas pulmonares. Nódulo densamente calcificado en la cisura menor. Densidades periféricas reticulares en ambos lóbulos inferiores, sin panalización. Grandes vasos mediastínicos de calibre y trayecto normal. Calcificaciones en la aorta y en los campos supraaórticos. No observo adenopatías mediastínicas. Corazón de tamaño normal. No observo alteraciones del pericardio.

Impresión diagnóstica:
Diminutos nódulos pulmonares, de aspecto indeterminado. Ateromatosis cálcica de la aorta.